Tomografía computada de tórax

Hallazgos:
Vía aérea principal permeable. No se observa focos de condensación ni nódulos pulmonares de carácter sospechoso. Superficies pleurales y pericardio sin alteraciones. Grandes vasos mediastínicos permeables y de calibre normal. Corazón de tamaño normal. Linfonodo hiliar derecho de 10 mm, sin cambios. No se observa adenopatías mediastínicas ni axilares. Linfonodo calcificado axilar izquierdo. Nódulo tiroideo izquierdo hipodenso de 13 mm, sin cambios. No se observa lesiones óseas traumáticas o destructivas en esqueleto torácico.

Impresión:
Estudio sin evidencias de diseminación torácica secundaria. Nódulo tiroideo izquierdo, sin cambios.